Hallazgos:
Examen técnicamente adecuado, con buena opacificación de la arteria pulmonar y sus ramas. No se observan defectos de llene en el árbol arterial pulmonar compatibles con trombos. Tronco de la arteria pulmonar de 23 mm de diámetro. Cámaras cardiacas de tamaño conservado, con relación VD/VI < 1. Grandes vasos mediastínicos sin alteraciones. No se observan linfonodos mediastínicos aumentados de tamaño. No se observa derrame pleural ni pericárdico. Árbol traqueo-bronquial principal permeable. Leve engrosamiento de las paredes bronquiales. Enfisema paraseptal de predominio apical bilateral. En el segmento apical posterior del lóbulo superior izquierdo se identifica un nódulo de bordes algo espiculados, de aproximadamente 19 mm de diámetro mayor (imagen 61). En el lóbulo inferior izquierdo también se identifican otros dos pequeños nódulos de base sub pleural de hasta 6 mm (imagen 200 y 227) No se identifican focos de condensación. Bandas atelectásicas bibasales. Fractura conminuta del arco costal posterior de la décima costilla izquierda asociado a hematoma de las partes blandas adyacentes de aproximadamente 56 x 40 mm, que impronta la pleura adyacente. En los segmentos óseos de la fractura ya mencionada, se observan algunas áreas osteolíticas y con remodelado endostal de la cortical interna, por lo que no se puede descartar una lesión ósea subyacente.

Impresión:
Examen sin evidencias de tromboembolismo pulmonar. Nódulo pulmonar apical izquierdo de aspecto sospechoso. Otros pequeños nódulos de naturaleza indeterminada. Fractura conminuta del arco costal posterior de la décima costilla izquierda, asociado a hematoma de las partes blandas adyacentes. No se puede descartar fractura en hueso patológico. Leve enfisema pulmonar.